Hallazgos:
Examen limitado por artefacto de movimiento respiratorio hacia las bases pulmonares. Árbol traqueo-bronquial principal permeable. No se observa focos de condensación ni nódulos sospechosos. Superficies pleurales y pericardio sin alteraciones. Corazón levemente aumentado de tamaño. Pequeña calcificación del anillo mitral. Grandes vasos mediastínicos de trayecto y calibre normales. Ateromatosis cálcica en la raíz aórtica y el arco aórtico. No se observa linfonodos mediastínicos aumentados de tamaño. Esqueleto torácico sin lesiones traumáticas ni destructivas. Pequeña hernia hiatal por deslizamiento. Nódulo hipodenso tiroideo derecho de aproximadamente 13 mm.

Impresión diagnóstica:
Cardiomegalia leve. Ateromatosis cálcica de la aorta. Pequeña hernia hiatal. Nódulo tiroideo derecho.